TOMOGRAFÍA COMPUTADA DE TÓRAX

HALLAZGOS:
Árbol tráqueo-bronquial principal permeable. Grandes vasos mediastínicos de trayecto y calibre normal. Calcificación de arco aortico y aorta abdominal. Calcificación de válvula aortica y mitral. Pulmones bien insuflados, sin imágenes de condensación. Nódulo triangular que pudiese corresponder a linfonodo intraparenquimatoso de 5 mm (imagen 87). Tres nódulos en relación a banda intraparenquimatosa ubicada en segmento basal lateral lóbulo inferior izquierdo de 6 mm. cada uno (imagen 95). No se observa derrame pleural. Se observa linfonodos mediastínico aumentados de tamaño en espacio prevascular (grupo 3) de 8mm linfonodo de 11 mm en espacio subaórtico (grupo 5). Corazón de tamaño normal. Cambios degenerativos de columna dorsal, con osteofitos dorsales.

IMPRESIÓN:
Nódulos pulmonares de caracteristicas indeterminadas. Leve aumento de tamaño de linfonodos mediastinicos.